Tomografía computada de tórax

Descripción de hallazgos:
Árbol traqueo-bronquial principal permeable. Pulmones adecuadamente insuflados, sin imágenes de condensación . Nódulo subpleural de 4 mm en lóbulo superior izquierdo (imagen 172) con aspecto de linfonodo. Enfisema centrolobulillar aislado. Superficies pleurales y pericardio sin alteraciones. Corazón de tamaño normal. Calcificación de arterias coronarias. Grandes vasos mediastínicos de trayecto y calibre normales. No se observan linfonodos mediastínicos aumentados de tamaño. Esqueleto torácico sin lesiones traumáticas ni infiltrativas evidentes.

Impresión:
Ateromatosis coronaria. Nódulo pulmonar de características benignas.